TC de tórax
Descripción de hallazgos: Tráquea y bronquios permeables, de calibre conservado. Enfisema pulmonar. Cambios cicatriciales apicales derechos asociado a leve dilatación bronquial. Bandas atelectásicas en el lóbulo inferior derecho, subdiafragmáticas. Disminución de volumen y bandas atelectásicas en la língula. Condensación y disminución de volumen en el lóbulo inferior izquierdo. Con uso de contraste endovenoso no se observan focos de necrosis pulmonar. Leve derrame pleural izquierdo. Grandes vasos mediastínicos de trayecto y calibre conservados. Arterio-esclerosis aórtica y de arterias coronarias. Vía venosa con extremo en vena cava superior. Linfonodos mediastínicos de tamaño normal. Linfonodos hiliares izquierdos levemente aumentados de tamaño. Sonda enteral avanzada al abdomen. Hernia de Bochdalek derecha con contenido adiposo. No se observan signos de lesión ósea destructiva. Pequeño nódulo hipodensos tiroideos izquierdo.
Impresión: Condensación y atelectasia en el lóbulo inferior izquierdo. Bandas atelectásicas en la língula y el lóbulo inferior derecho. Leve derrame pleural izquierdo. Ateromatosis aortocoronaria.